Descripción de hallazgos: Arbol traqueobronquial principal permeable. Pulmones bien insuflados. Han aparecido 2 nódulos contiguos de 4 mm en el segmento anterior del lóbulo superior izquierdo y uno de 3 mm en el segmento anterior del lóbulo superior derecho. Persiste nódulo de 2 mm en el lóbulo medio derecho ya visible en el examen previo. Vasos mediastínicos sin alteraciones. Silueta cardiaca dentro de límites normales. No observo adenopatías hiliares ni mediastínicas. Pequeños linfonodos axilares. No observo derrame pleural.
Impresión: Nódulos pulmonares en los segmentos descritos, tres de reciente aparición.